TC de tórax

Descripción de hallazgos:
Examen en inspiración parcial. Árbol tráqueo-bronquial principal permeable. Atelectasias bibasales subsegmentarias. Opacidades en vidrio esmerilado pulmonares bilaterales en regiones posteriores, que pueden ser secundarias a hipoinsuflacion. No se cuenta con adquisición en prono. No se observan imágenes de condensación ni nódulos mayores de 4 mm. Superficies pleurales y pericárdicas sin alteraciones. Corazón aumentado de tamaño en forma global. Ateromatosis cálcica aorto-coronaria. Electrodos marcapasos en aurícula derecha, ventrículo derecho y pared del VI a través del seno coronario. Calibre del tronco y la arteria pulmonar de calibre normal. Grandes vasos mediastínicos de trayecto y calibre normales. No se observan linfonodos mediastínicos aumentados de tamaño. Esqueleto torácico sin lesiones traumáticas ni infiltrativas evidentes. Signos de daño renal crónico bilateral.

Impresión diagnóstica:
Cardiomegalia global. Ateromatosis cálcica aorto-coronaria. Marcapaso definitivo. Atelectasias bibasales.